Informe de TC de tórax
Hallazgos: Árbol traqueo-bronquial principal permeable. Leve dilatación bronquial cilíndrica basal izquierda. No se observan focos de condensación. Pequeños nódulos pulmonares izquierdos que no han variado desde 2008. No se identifica nuevos nódulos. Persiste tenue patrón de atenuación en mosaico pulmonar bilateral, de predominio superior. Se ha resuelto el foco de vidrio esmerilado basal derecho presente en el estudio anterior. Superficies pleurales y pericardio normales, sin derrame. Grandes vasos mediastínicos de calibre y trayecto normal. Leve ateromatosis aórtica y subclavia izquierda. Corazón de tamaño normal. Calcificación en la válvula aórtica. Linfonodos hiliares y mediastínicos de tamaño normal. Nódulos tiroideos. Reservorio de quimioterapia en región pectoral derecha con extremo distal del catéter en vena cava superior. Fragmento de catéter venoso central izquierdo con extremo distal en vena cava superior. No se identifican lesiones óseas de aspecto agresivo.
Impresión: Tenue patrón en mosaico que podría estar en contexto de obstrucción de la vía aérea pequeña, sin cambios. Nódulos tiroideos. Ateromatosis aórtica y subclavia izquierda.